Informe de TC de tórax
Descripción de hallazgos: Examen técnicamente adecuado, con buena opacificación de la arteria pulmonar y sus ramas. No se observan defectos de llene en el árbol arterial pulmonar compatibles con trombos. Tronco de la arteria pulmonar de 22 mm de diámetro. Cámaras cardiacas de tamaño conservado, con relación VD/VI < 1. Grandes vasos mediastínicos sin alteraciones. No se observan linfonodos mediastínicos aumentados de tamaño. Superficies pleurales y pericardio sin alteraciones. Árbol traqueo-bronquial principal permeable. Leve engrosamiento bronquial principalmente en el lóbulo inferior derecho, parte del lóbulo medio y de língula asociado a algunas impactaciones mucosas y algunos nodulillos centro lobulillares en el lóbulo inferior derecho. No se observan imágenes de condensación ni nódulos pulmonares sospechosos mayores de 6 mm. Atelectasias subsegmentarias bibasales. Leve enfisema paraseptal, mas acentuado el lóbulos superiores. Esqueleto torácico sin lesiones infiltrativas evidentes. Alambres de esternotomía en línea media y electrodos epipericárdicos.
Impresión: Examen sin evidencias de tromboembolismo pulmonar. Leve enfisema paraseptal Signos de bronquiolitis infecciosa.